Tomografía computada de tórax
Hallazgos: Árbol tráqueo-bronquial principal permeable. Grandes vasos mediastínicos de trayecto y calibre normal. Ateromatosis cálcica aórtica Pulmones bien insuflados, sin imágenes de condensación. Leve enfisema paraseptal y centrolobulillar en segmentos apicales de lóbulos superiores bilateral. Dos pequeños nodulos calcificados en el segtmento anterior del lóbulo superior derecho. No se observa derrame pleural. No se observa linfonodos mediastínicos aumentados de tamaño. Corazón de tamaño normal. Calcificación de 11mm en relación al diafragma derecho.
Impresión diagnóstica: Leve enfisema apical bilateral